Informe de TC de tórax
Hallazgos: Árbol traqueobronqueal principal permeable. Se han resuelto los focos de vidrio esmerilado bilaterales, persistiendo actualmente tenue retículo y vidrio esmerilado en algunas regiones donde se ubican previamente, predominantemente izquierda, de aspecto residual. No se observan focos de condensación ni nódulos sospechosos. Pequeñas bandas parenquimatosas bibasales. Resolución completa del derrame pleural derecho con reexpansión total del lóbulo inferior derecho. Grandes vasos mediastínicos de calibre normal. Origen común de arteria carótida común izquierda y tronco braquiocefálico derecho. Aumento de tamaño de la adenopatía paracardíaca derecha, actualmente mide 11 mm (previo 8 mm) y aparecido una cercana de 6 mm. No se observan otros linfonodos mediastínicos aumentados de tamaño. Esqueleto torácico sin lesiones de aspecto agresivo.
Impresión: Aumento de tamaño de la adenopatía paracardíaca derecha y aparición de una contigua. Resolución de los focos de vidrio esmerilado visibles previamente, persistiendo algunas opacidades de aspecto residual. Resolución completa del derrame pleural derecho con reexpansión del LID.